TC de tórax
Hallazgos: Vía aérea principal permeable. No se observa imágenes de condensación. Bandas atelectásicas en lóbulos inferiores. No se observa derrame pleural. Superficies pleurales lisas. Grandes vasos mediastínicos de calibre conservados. Subclavia derecha nace medial en el cayado con trayecto retroesofágico. Placas de ateromas calcificadas parietales aórticas y en troncos supraaórticos. Corazón de tamaño conservado. Extensas calcificaciones en plano valvular aórtico. No se observa linfonodos mediastínicos mayores de 10 mm.
Impresión: Valvulopatía aórtica. Arteria subclavia derecha aberrante como variante. Ateromatosis cálcica aórtica y de tronco supraaórticos.